INFORME DE TC DE TÓRAX

ANTECEDENTES CLÍNICOS:
TVP, sospecha de tromboembolismo pulmonar.

HALLAZGOS:
Adecuado contraste de la arteria pulmonar y sus ramas. No se observa defectos de llene sugerentes de trombos. Tronco arterial pulmonar de calibre normal. Corazón de tamaño conservado. No se observa derrame pericárdico. Aorta torácica de calibre normal, con algunas calcificaciones parietales. No se observa adenopatías. No se identifica derrame pleural. Vía aérea principal permeable. No se observa condensaciones ni nódulos sospechosos. Esqueleto torácico sin lesiones destructivas. Acentuada incurvación escoliótica de columna dorsolumbar de convexidad derecha.

IMPRESIÓN:
Sin evidencias de tromboembolismo pulmonar. Ateromatosis aórtica.